Tomografía computada de tórax
Hallazgos: Examen técnicamente adecuado, con buena opacificación de la arteria pulmonar y sus ramas. No se observan defectos de llene en el árbol arterial pulmonar compatibles con trombos. Tronco de la arteria pulmonar de 23 mm de diámetro. Relación VD/VI < 1. Ambos valores en rango normal. Grandes vasos mediastínicos sin alteraciones. Reservorio de quimioterapia con extremo distal en la aurícula derecha.. No se observan linfonodos mediastínicos aumentados de tamaño. Corazón de tamaño normal. Extensa condensación atelectásica que compromete el lóbulo inferior derecho. Pequeño foco de condensación a izquierda a nivel lingular. Engrosamiento septal difuso, de predominio en el pulmón izquierdo, que puede corresponder a congestión pulmonar. Derrame pleural con componente intracisural bilateral, de predominio a derecha. Pequeño derrame pleural loculado en al aspecto postero-medial derecho. Árbol traqueo-bronquial principal permeable. Esqueleto torácico sin lesiones. Líquido libre intraabdominal.
Impresión: Examen sin evidencias de tromboembolismo pulmonar. Gran condensación atelectásica que compromete el lóbulo inferior derecho. Pequeño foco de condensación lingular. Derrame pleural con componente intracisural bilateral, de predominio a derecha. Pequeño derrame pleural loculado en al aspecto postero-medial derecho. Engrosamiento septal difuso, de predominio en el pulmón izquierdo, que puede corresponder más probablemente a congestión pulmonar. Evaluar post cuadro agudo dado que no es posible descartar completamente el origen carcinomatoso.